HALLAZGOS:
Examen técnicamente limitado por artefacto de movimiento respiratorio, lo que dificulta la evaluación de las arterias segmentarias para ambos lóbulos inferiores. Sin embargo, con buena opacificación de la arteria pulmonar y sus ramas principales. No se observan defectos de llene en el árbol arterial de ambas ramas pulmonares principales y segmentarias proximales compatibles con trombos. Tronco de la arteria pulmonar de 23 mm de diámetro, aproximadamente. Cámaras cardiacas de tamaño conservado, con relación VD/VI < 1. Restantes grandes vasos mediastínicos sin alteraciones. Catéter reservorio en tejido celular subcutáneo de región supraclavicular derecha, con extremo distal en vena cava superior. No se observan linfonodos mediastínicos aumentados de tamaño. Superficies pleurales y pericardio sin alteraciones. No se observa derrame. Árbol traqueo-bronquial principal permeable. No se observan imágenes de condensación ni nódulos. Esqueleto torácico sin lesiones traumáticas ni infiltrativas evidentes.

IMPRESIÓN:
Examen técnicamente limitado por artefacto de movimiento. Sin evidencias de tromboembolismo pulmonar en troncos principales y ramas segmentarias proximales.